Hallazgos: Tráquea y bronquios principales permeables. Existe un significativo aumento del tamaño y número de los implantes secundarios pulmonares bilaterales, a modeo de ejemplo la masa central, obstructiva bronquial en el lóbulo inferior derecho mide 40 mm (en estudio previo 31 mm). También se ha aumentado de tamaño en forma muy significativa adenopatías mediastínicas e hiliares bilaterales, a modo de ejemplo una adenopatía subcarinal, mide 38 mm de diámetro menor (en estudio previo 17 mm) adenopatía paratraqueal derecha de 37 mm (no visible en estudio previo), esta última desplaza a la vena cava superior hacia anterior, produciendo una leve estenosis de esta. dichas adenopatías se observan acentuadamente vascularizadas. La aorta y arteria pulmonar muestran calibre normales. No observo derrame pleural ni pericárdico. No observo lesiones óseas destructivas.
Impresión: Control de neoplasia diseminada que muestra hallazgos de progresión de la enfermedad, significativo aumento del tamaño y número de nódulos y masas pulmonares, y significativo aumento de tamaño de adenopatías mediastínicas hipervascularizadas.